TC DE TÓRAX
DESCRIPCIÓN DE HALLAZGOS: Vía aérea principal permeable. No se observan imágenes de condensación, nódulos pulmonares. Se ha resuelto derrame pleural observado previamente. Superficies pleurales y pericárdica sin alteraciones. Corazón de tamaño normal. Grandes vasos mediastínicos de calibre y trayecto normales. El tronco de la arteria pulmonar mide 27 mm. y la aorta ascendente mide 31 mm. No se observan linfonodos mediastínicos de más de 10 mm de diámetro. Esqueleto torácico sin alteraciones destructivas.
IMPRESIÓN: Sin evidencia de diseminación a tórax.